INFORME DE TC DE TÓRAX
HALLAZGOS: Vía aérea principal permeable. No se observa condensaciones ni nódulos pulmonares. Leve enfisema pulmonar paraseptal y trazas de enfisema centrolobulillar. Atelectasia parcial basal del lóbulo inferior izquierdo. Leve derrame pleural izquierdo. Grandes vasos mediastínicos permeables. Imagen lineal hipodensa en el lumen de la vena cava superior, que puede corresponder a trombo. Placa de ateroma hipodensa el origen de la arteria subclavia, que determina estenosis menor del 50% de diámetro. Corazón de tamaño normal. No se observa derrame pericárdico. Tampoco se observaron adenopatías. Enfisema de partes blandas de la pared torácica izquierda y epigastrio. No se observa lesiones óseas destructivas. Neumoperitoneo y líquido libre peritoneal laminar perihepático y en gotiera parietocólica izquierda. Dos defectos hipodensos cuneiformes en el bazo. Lesión quística de aspecto simple en el en el lóbulo hepático izquierdo de 25 mm.
IMPRESIÓN: Atelectasia parcial del lóbulo inferior izquierdo. Leve derrame pleural izquierdo. Ateromatosis en el origen de la arteria subclavia izquierda. Imagen sugerente de trombo en el lumen de la vena cava superior. Lesiones de aspecto isquémico esplénicas. Neumoperitoneo, enfisema de partes blandas toracoabdominal y leve cantidad líquido libre peritoneal, posiblemente contexto postquirúrgico.